Tomografía computada de tórax

Descripción de hallazgos:
Examen técnicamente adecuado con suficiente opacificación de la arteria pulmonar y sus ramas. No se identifican defectos de lleno en la arteria pulmonar, sus ramas principales o segmentarias que sugieran tomas. Arteria pulmonar de calibre normal. Relación VD / VI menor a 1. Corazón de tamaño normal. Grandes vasos del mediastino de calibre normal. Linfonodos mediastínicos de tamaño conservado. Vía aérea principal permeable. Persiste el engrosamiento parietal bronquial difuso, al cual se le han agregado múltiples nódulos centrolobulillares bilaterales, predominantemente en vidrio esmerilado, más numerosos en ambas bases, algunos adoptando disposición en árbol en brote. También han aparecido algunos focos de vidrio esmerilado biapicales. Superficies pleurales lisas. No hay evidencias de derrame pleural ni neumotórax. El resto del examen no muestra otros cambios significativos que consignar.

Impresión:
Examen sin evidencias de trombos de embolismo pulmonar. Aparición de compromiso inflamatorio-infeccioso bilateral difuso de la vía aérea pequeña, principalmente en ambas bases.